TC de tórax

Hallazgos:
Vía aérea principal permeable. No se observa imágenes de condensación ni nódulos sospechosos. Nódulo calcificado de 2 mm en segmento superior del lóbulo inferior derecho, benigno. Superficies pleurales sin alteraciones. Grandes vasos mediastínicos de calibre conservado. Corazón de tamaño normal. Leve cantidad de derrame pericárdico. No se observan linfonodos mediastínicos aumentado de tamaño. No se observan lesiones óseas destructivas en el esqueleto torácico. Deformidad de la caja torácica en pectus excavatum, con índice de Haller de 4,4 medido a nivel de la unión cuerpo- xifoidea. Tilt esternal de aproximadamente 17° respecto de la horizontal, con inclinación hacia la derecha. Esta deformidad determina compresión de la aurícula derecha.

Impresión:
Leve derrame pericárdico.